TC de tórax

Hallazgos:
Examen técnicamente adecuado, con buena opacificación de la arteria pulmonar y sus ramas. No se observan defectos de llene en el árbol arterial pulmonar compatibles con trombos. Tronco de la arteria pulmonar de 23 mm de diámetro. Cámaras cardiacas de tamaño conservado, con relación VD/VI menor a 1. Leve derrame pericárdico. Grandes vasos mediastínicos sin alteraciones. Adenopatías axilares bilaterales, redondeadas, de mayor cantidad a izquierda de hasta 10 mm. Linfonodos en la cadena mamaria interna izquierda de hasta 7 mm y otro epipericardico de 9 mm. Leve derrame pleural derecho. No se observa derrame pleural izquierdo. Árbol traqueo-bronquial principal permeable. No se observan focos de condensación ni nódulos sospechosos. Bandas atelectásicas bibasales subsegmentarias mayores a izquierda. En esqueleto torácico no se observan lesiones óseas destructivas. Cambios degenerativos dorsales. Disminución difusa de la densidad hepática. Aerobilia de mayor cuantía en el lóbulo hepático izquierdo, visible en exámenes previos.

Impresión diagnóstica:
Examen sin evidencias de tromboembolismo pulmonar. Leve derrame pleural derecho y pericárdico.